Informe de TC de tórax

Hallazgos:
Tráquea permeable. Abundantes secreciones en la tráquea y bronquio fuente izquierdo, se extienden hacia distal ocluyendo por completo los bronquios para los lóbulos inferiores y algunos bronquios segmentarios de dichos lóbulos. Foco de condensación y atelectasia de los segmentos basales posterior bilateral del lóbulo inferior izquierdo. Pequeño foco de relleno alveolar y atelectasias en banda en el segmento basal posterior del lóbulo inferior derecho. Numerosas densidades centrolobulillares en vidrio esmerilado en la región posterior de los lóbulos superiores, parcialmente que en el lóbulo medio y en mayor medida en los lóbulos inferiores. No se observa derrame pleural ni neumotórax. Grandes vasos mediastínicos permeables. Dilatación de arterias bronquiales hasta 3 mm. Corazón de tamaño normal, no se observa derrame pericárdico. Algunos linfonodos hiliares y supraclaviculares izquierdos de hasta 10 mm. No se observa lesiones óseas de carácter agresivo.

Impresión:
Focos de condensación de los lóbulos inferiores, mayor a izquierda y nódulos centrolobulillares bilaterales, asociados a obstrucción bronquial por secreciones, compatible con neumonía aspirativa. Dilatación de arterias bronquiales.